Informe de TC de tórax

Hallazgos:
Vía aérea principal permeable. No se observa focos de condensación. Nódulo sólido de 5 mm en el segmento basal posterior del lóbulo inferior izquierdo (imagen 243). Pequeños nódulos de 3 mm en el segmento apical del lóbulo superior derecho (imagen 124) y anterior del lóbulo superior izquierdo (imagen 123). Nódulo sólido lingular de 4 mm (imagen 213). Superficies pleurales y pericardio sin alteraciones. Corazón de tamaño normal. Grandes vasos mediastínicos de trayecto y calibre normales. Adenopatías mediastínicas prevasculares, subaórticas, paratraqueales superiores derechas y paratraqueales inferiores bilaterales y subcarinales algunas parcialmente calcificadas, la de mayor tamaño de 12 mm en el eje menor. Pequeñas adenopatías axilares bilaterales. Esqueleto torácico sin lesiones.

Impresión:
Adenopatías mediastínicas y axilares, inespecíficas. Nódulos pulmonares bilaterales de naturaleza indeterminada.